TC DE TÓRAX

HALLAZGOS:
Vía aérea principal permeable. No se observa focos de condensación ni nódulos pulmonares. Discreto retículo subpleural en el lóbulo superior izquierdo, posiblemente cambios actínicos. No se observa derrame pleural. Glándula tiroides con nódulo hipodenso a izquierda. Grandes vasos mediastínicos permeables y de calibre normal. Escasas placas de ateroma parietales no calcificadas en la aorta descendente. Corazón de tamaño normal, no se observa derrame pericárdico. Linfonodos mediastínicos de tamaño normal. Reservorio de quimioterapia en la región pectoral derecha, con extremo de catéter en vena cava superior. Sin cambios significativos el área esclerosis del octavo arco costal izquierdo anterior. Discreta alteración de la densidad ósea de arcos costales anteriores izquierdos superiores, que no ha variado, también puede estar en contexto de cambios actínicos. No se observa otras lesiones óseas.

IMPRESIÓN DIAGNÓSTICA:
Nódulo tiroideo izquierdo. Foco esclerótico costal izquierdo, sin cambios. Ateromatosis aórtica.